TOMOGRAFÍA COMPUTADA DE TÓRAX

HALLAZGOS:
Árbol tráqueo-bronquial principal permeable. Imágenes de impactación mucosa en el lóbulo medio y língula y engrosamiento bronquial bilateral. Bronquiectasias cilíndricas en lóbulos superiores, lóbulo medio y língula, sin cambios significativos. Retículo subpleural bilateral de predominio posterior, más marcado a derecha, asociado a escasas bronquiolectasias por tracción. No se observa panal. Nódulos en vidrio esmerilado centrolobulillares en lóbulo medio, língula, segmento basal medial del lóbulo inferior derecho y segmento basal posterior del lóbulo inferior izquierdo, con algunas imágenes de árbol en brote, de mayor número que en estudio previo. Disminución de las áreas periféricas de vidrio esmerilado del segmento basal anteromedial del lóbulo inferior izquierdo. Nódulo sólido de 15 mm en el segmento basal posterior del lóbulo inferior izquierdo, asociado a bronquiectasia, de mayor tamaño que en estudio previo (anteriormente medía 11 mm, imagen 141). Nódulo sólido en el mismo segmento, de 6 mm, sin cambios (Imagen 178). Opacidad pulmonar focal periférica del segmento posterior del lóbulo superior derecho, que retrae la superficie pleural, con broncograma aéreo, que ha aumentado significativamente de tamaño, de 14 a 22 mm (imagen 96). Ha aparecido una opacidad nodular en vidrio esmerilado de 10 mm en el segmento superior del lóbulo inferior derecho (imagen 118). Engrosamiento pleuro-parenquimatoso periférico en lóbulos superiores y segmentos superiores de los lóbulos inferiores, sin cambios. Trazas de enfisema centrilobulillar en lóbulo inferior izquierdo, sin cambios. Superficie pleural y pericardio sin alteraciones. No se observa derrame pleural. Grandes vasos mediastínicos de trayecto y calibre normal. Algunas placas ateromatosas calcificadas en el arco aórtico, aorta descendente y vasos coronarios. Corazón de tamaño normal. No se observa linfonodos mediastínicos ni hiliares aumentados de tamaño, algunos están calcificados. No se ven aprecian lesiones óseas traumáticas ni destructivas.

IMPRESIÓN:
Bronquiectasias y signos inflamatorios de la vía aérea pequeña bilaterales. Engrosamientos pleuropulmonares bilaterales, inespecíficos, pueden estar en contexto de fibroelastosis pleuropulmonar. Signos de enfermedad intersticial basal, con patrón indeterminado. Opacidad pulmonar focal del lóbulo superior derecho, de significativo mayor tamaño, sospechosa de una lesión neoplásica. Nódulos pulmonares en lóbulo inferior izquierdo, uno de ellos de significativo mayor tamaño que en estudio previo. Ateromatosis cálcica aortocoronaria.